TC DE TÓRAX
DESCRIPCIÓN DE HALLAZGOS: Árbol traqueo-bronquial principal permeable. Escaso enfisema paraseptal apical bilateral. Atelectasias subsegmentaria bibasales. Quiste de 4.6 mm en el segmento lateral del LID Algunas imágenes parcheadas en vidrio esmerilado en ambos lóbulos inferiores, peribronquial. Nódulo de 15 mm, en el segmento superior del LII, con broncograma aéreo. Superficies pleurales y pericardio sin alteraciones. Corazón de tamaño normal. Grandes vasos mediastínicos de trayecto y calibre normales. El tronco de la arteria pulmonar mide 20 mm., la raíz de la aorta mide 26 mm. Arterias bronquiales levemente dilatadas. Ateromatosis aórtica calcificada. No se observan linfonodos mediastínicos aumentados de tamaño. Cambios quirúrgicos en esófago distal. Esqueleto torácico sin lesiones.
IMPRESIÓN DIAGNÓSTICA: Imágenes en vidrio esmerilado y nódulo peribronquial que pueden corresponder a compromiso inflamatorio-infeccioso. Se sugiere controlar. Enfisema pulmonar Ateromatosis aortica